HALLAZGOS: Árbol traqueobronquial principal permeable Grandes vasos mediastínicos de calibre y trayecto habitual. No se observan focos de condensación. Algunos nódulos pulmonares periféricos de hasta 3 mm y un nódulo con base en cisura menor derecha con aspecto de linfonodo de 7 mm, sin cambios significativos. No se observa derrame pleural ni pericárdico No se identifica adenopatías mediastínicas Corazón de tamaño normal. Algunas placas de ateromatosis calcificada aorticas y en arteria coronaria izquierda. Posible foco enostótico en el sexto arco costal izquierdo. No se observan lesiones destructivas en el esqueleto óseo torácico. Pequeños nódulos hipodensos tiroideos bilaterales.
IMPRESIÓN: Pequeños nódulos pulmonares bilaterales inespecíficos, sin cambios significativos. Ateromatosis calcificada aórtica y coronaria.